TC de tórax

Hallazgos:
Adecuado contraste de arteria pulmonar y ramas principales. No se observa defectos de llene sugerentes de trombos. El tronco de la arteria pulmonar mide 27 mm. Corazón de tamaño conservado. Válvula mitral protésica. Aorta torácica de calibre y trayecto normales. Linfonodos mediastínicos e hiliares de tamaño normal. Vía aérea principal permeable. No se observan imágenes de condensación. No se observa derrame pleural ni neumotórax. Alambres de cerclaje esternales continuos. Marcapasos con electrodos en aurícula y ventrículo derechos. Pequeña hernia hiatal por deslizamiento.

Impresión diagnóstica:
Examen sin evidencias de tromboembolismo pulmonar.